TC DE TÓRAX

HALLAZGOS:
Vía aérea principal permeable. Extensos focos de condensación en lóbulo superior derecho, segmento medial del lóbulo medio y segmentos superior y basal posterior del lóbulo inferior derecho. Otros pequeños focos de relleno alveolar en los segmentos lateral del lóbulo medio y basal anterior del lóbulo inferior derecho. Moderado enfisema pulmonar paraseptal y centrolobulillar de predominio en lóbulos superiores. Derrame pleural derecho leve. No se identifica derrame pericárdico. Corazón de tamaño normal. Grandes vasos mediastínicos trayecto y calibre normales. Linfonodos mediastínicos paratraqueales superiores derechos e inferiores bilaterales, subcarinales e hiliares derechos aumentados de tamaño hasta 16 mm. El estudio con ventana ósea no muestra lesiones torácicas traumática ni destructivas.

IMPRESIÓN:
Hallazgos compatibles con neumonía multifocal derecha. Adenopatías mediastínicas e hiliares derechas. Leve derrame pleural derecho. Moderado enfisema pulmonar.